Tomografía computada de tórax
Descripción de hallazgos: Árbol traqueobronquial principal permeable. Opacidades reticulares periféricas bilaterales, sin cambios. Nódulo en segmento lingular inferior de leve mayor tamaño, actualmente mide 7 mm y medía 6.6 mm (imagen 94). No se identifica nódulo anteriormente descrito en el segmento medial del lóbulo medio. Nódulo en el segmento apical del lóbulo superior derecho, mide 3,5 mm, sin cambios. (imagen 26). Superficies pleurales sin alteraciones. Corazón de tamaño conservado. Pericardio sin alteraciones. Grandes vasos mediastínicos de trayecto y calibre conservados. Calcificaciones parietales aórticas, coronarias y en planos valvulares aórtico y mitral. Linfonodos mediastínicos de hasta 9 mm, sin cambios. Esqueleto torácico sin lesiones destructivas. Lesión infiltrativa de la unión gastroesofágica impresiona sin cambios significativos respecto del examen previo, se estimó de aproximadamente 25 mm. No se observa prótesis esofágica.
Impresión diagnóstica: Desaparición del nódulo del lóbulo medio. Resto del examen sin variaciones significativas.